INFORME DE TC DE TÓRAX
DESCRIPCIÓN DE HALLAZGOS: Árbol tráqueo bronquial principal permeable. Atelectasia parcial del segmento lateral del lóbulo medio y subsegmentaria del segmento basal posterior izquierdo. Escaso vidrio esmerilado peribronquial basal bilateral. Pequeño nódulo pulmonar de 5 mm en segmento superior del lóbulo superior izquierdo, con imagen de broncograma aéreo (imagen 51). Se observan otros nódulos menores de 3 mm, en lóbulo superior derecho, segmento superior del lóbulo inferior derecho y segmento ápico posterior del lóbulo superior izquierdo (imagen 76, 85, 36). Superficies pleurales y pericardio sin alteraciones. Corazón aumentado de tamaño. Grandes vasos mediastínicos de calibre y trayecto conservado. Linfonodo paratraqueal derecho de hasta 10 mm. Pequeña hernia diafragmática posterior derecha, de contenido adiposo. Cambios degenerativos multisegmentarios en columna dorsal.
IMPRESIÓN: Atelectasias en el lóbulo medio y basal posterior izquierdo. Pequeños nódulos pulmonares de aspecto indeterminado. Cardiomegalia.